TC de tórax

Hallazgos:
Árbol tráqueo-bronquial principal permeable. Pulmones bien insuflados, sin sombras de condensación Enfermedad intersticial difusa caracterizada por imágenes reticulares periféricas con aumento difuso de la atenuación en vidrio esmerilado, escasa panalización y bronquiolectasias por tracción de ubicación periférica y basal, sin gradiente apico-basal evidente y respeto relativo de los senos costofrenicos posteriores. Nódulo de 3,5 mm en el segmento posterior del lóbulo superior derecho y dos de 4 mm en el segmento superior del lóbulo inferior derechos. A izquierda presenta nódulos menores de 5 mm, dos en el segmento anterior y otro en el segmento apicoposterior del lóbulo superior. No se observa derrame pleural. Linfonodos mediastínicos prevasculares de hasta 6 mm Corazón de tamaño normal. Calcificaciones en arterias coronarias. Grandes vasos mediastínicos de trayecto y calibre normal. Calcificaciones parietales aorticas. Incidentalmente se identifica imagen quistica ovalada de 14 mm en segmento hepático VII y granulomas calcificados en el bazo

Impresión:
Enfermedad intersticial difusa con presencia de elementos de fibrosis pudiendo corresponder a neumonia intersticial usual o neumonia intersticial no específica fibrosa. Nódulos pulmonares de aspecto inespecífico.